TOMOGRAFÍA COMPUTADA DE TÓRAX

HALLAZGOS:
Árbol traqueo-bronquial principal permeable. No se observa imágenes de condensación. Nódulos pulmonares bilaterales, distribuidos al azar, algunos con calcificaciones, el mayor de 6 mm en el segmento basal lateral del lóbulo inferior derecho (imágen 176). Opacidades reticulares y engrosamiento septal en el segmento apical del lóbulo superior derecho y en la periferia del lóbulo superior derecho y lóbulo medio, asociadas a leve dilatación bronquial y signos de disminución de volumen. Quiste pulmonar peribronquial de 13 mm, de paredes finas, en el segmento basal lateral del lóbulo inferior izquierdo, asociado a leve dilatación del bronquio adyacente. Superficies pleurales y pericardio sin alteraciones. Corazón de tamaño normal. Grandes vasos mediastínicos de calibre normal. Placas parietales calcificadas en la aorta, tronco arterial braquiocefálico y carótida común izquierda. No se observa linfonodos mediastínicos ni axilares aumentados de tamaño. Esqueleto torácico sin lesiones traumáticas ni infiltrativas evidentes. Signos de mastectomía derecha. Dilatación de vía biliar intra y extrahepática hasta 10 mm.

IMPRESIÓN:
Cambios de aspecto secuelar post actínico pulmonares derechos. Pequeños nódulos pulmonares bilaterales, de naturaleza indeterminada. Ateromatosis aórtica y de vasos supraaórticos.